INFORME DE TC DE TÓRAX
DESCRIPCIÓN DE HALLAZGOS: Vía aérea principal permeable. No se observa focos de condensación. Bandas atelectásicas bibasales. Atelectasia segmentaria medial en el lóbulo medio. Pequeños nódulos pulmonares bilaterales de distribución al azar, que varían entre 2 y 6 mm (al menos 10). Leve enfisema pulmonar centrolobulillar. Superficie pleural lisa, sin derrame. Grandes vasos mediastínicos permeables. Placas de ateroma parcialmente calcificadas parietales aórticas y en troncos supraaórticos. Corazón de tamaño normal, sin derrame pericárdico. Calcificaciones en arterias coronarias. Masa sólida cervical inferior derecha, de aproximadamente 46 x 42 mm, con algunas áreas hipodensas, que determina compresión de la vena yugular interna derecha. Linfonodos mediastínicos paratraqueales superiores derechos aumentados de tamaño hasta 13 mm en el eje menor. Nódulo sólido en el cuadrante inferoexterno de la mama izquierda de 18 mm. Esqueleto torácico sin lesiones destructivas. Nódulo con calcificaciones gruesas en el lóbulo tiroideo derecho, de 10 mm. Pequeña hernia hiatal por deslizamiento.
IMPRESIÓN: Masa sólida cervical inferior derecha de aspecto neoplásico, puede corresponder a conglomerado de adenopatías. Adenopatías mediastínicas superiores derechas. Pequeños nódulos pulmonares bilaterales, sugerentes de implantes secundarios. Nódulo mamario izquierdo. Leve enfisema pulmonar. Ateromatosis aortocoronaria. Pequeña hernia hiatal.